Hallazgos: Tráquea y bronquios permeables. Atelectasia cicatricial en el lóbulo superior derecho asociado a dilatación bronquial que compromete especialmente el segmento apical. Granuloma calcificado en el lóbulo medio. En el segmento anterior del lóbulo superior izquierdo se observa un nódulo de 4 mm. de diámetro no calcificado . En el lóbulo inferior izquierdo se observan dos opacidades nodulares de 3-4 mm. en el segmento anterior y lateral. Bronquiectasias en el lóbulo inferior derecho asociado a disminución de densidad del parénquima pulmonar en el segmento superior, compatible con una enfermedad obstructiva de la vía aérea distal. Superficies pleurales normales. Gran vasos de configuración y calibre conservado. Calcificaciones parietales aórticas. Corazón de tamaño normal. No se observan linfonodos mediastínicos o hiliares aumentados de tamaño. Dilatación de arterias bronquiales para el lóbulo superior derecho.
Impresión: Atelectasia cicatricial parcial del lóbulo superior derecho y bronquiectasia en el lóbulo inferior de este mismo lado con aspecto de secuela de tuberculosis. Nódulo en el lóbulo superior izquierdo y opacidades nodulares en el lóbulo inferior izquierdo de aspecto tomográfico indeterminado. Se sugiere controlar. Ateromatosis aórtica.